Informe de TC de tórax
Hallazgos: Examen técnicamente adecuado, con buena opacificación de la arteria pulmonar y sus ramas. Se identifican múltiples defecto de llene en la arteria pulmonar derecha y en las ramas segmentarias y sub-segmentarias de la arteria pulmonar derecha, también se observan en las segmentarias de la arteria pulmonar izquierda, compatible de tromboembolismo pulmonar agudo. El tronco de la arteria pulmonar mide 28 mm. Cavidades cardíacas de tamaño conservado, con relación VD/ VI mayor a 1. Grandes vasos mediastínicos de trayecto calibre normal. Algunas calcificaciones parietales en el arco aórtico y arterias coronarias. No se identifican linfonodos mediastínicos ni hiliares mayores de 10 mm. Superficies pleurales y pericardio sin alteraciones evidentes. Tráquea y bronquios principales permeables. No han aparecido focos de condensación pulmonar ni nódulos. Esqueleto torácico sin lesiones traumáticas ni infiltrativas, espondilosis dorsal.
Impresión: Extenso tromboembolismo pulmonar agudo bilateral con signos de sobrecarga derecha.